Hallazgos:
Aorta torácica permeable, sin imágenes parietales espontáneamente hiperdensas ni flap de disección, con escasas placa de ateroma parcialmente calcificadas. Válvula aórtica tricúspide, presenta fusión parcial de los velos coronarios y un área de no coaptación en diástole de aproximadamente 0.41 cm2. Las medidas de la raíz de la aorta en sístole son (en mm): · Plano valvular: 25. · Región sinusal: 38. · Unión sinotubular: 39. · Aorta ascendente: 42. La aorta ascendente presenta un diámetro máximo de 55 m previo a la emergencia del tronco braquiocefálico. Origen de los tronco supraaórticos, tronco celiaco, arteria mesentérica superior y arterias renales permeables. Tronco de la arteria pulmonar de calibre normal. Corazón de tamaño conservado. Linfonodos mediastínicos de tamaño normal. Vía aérea principal permeable. No se observan focos de condensación. Bandas atelectásicas en los lóbulos inferiores. No se visualiza el lóbulo tiroideo izquierdo. No se observa derrame pleural.

Impresión:
Aneurisma de aorta ascendente. Insuficiencia aórtica severa. Ateromatosis cálcica aórtica leve.